Informe de TC de tórax
Hallazgos: Árbol traqueo-bronquial principal permeable. Algunas bronquiectasias cilíndricas bibasales y en el lóbulo superior derecho. Engrosamientos pleuropulmonares apicales bilaterales, mayor a derecha, de aspecto secuelar. Opacidad de vidrio esmerilado en el segmento apical y posterior del lóbulo superior. Nódulos pulmonares calcificados derechos de hasta 10 mm, benignos. Nódulo de 7 mm sólido en el segmento apical del lóbulo superior derecho (imagen 50). Engrosamiento reticular periférico de lóbulos inferiores, mayor a derecha, asociado a bronquiectasias y bronquiolectasias por tracción y tenue vidrio esmerilado. No se observa panal. Superficies pleurales y pericardio sin alteraciones. Corazón de tamaño conservado, con imágenes de infiltración adiposa en la pared septal apical del VI, posiblemente por secuelas isquémicas. Arteria pulmonar de diámetro de 34 mm, resto de los grandes vasos mediastínicos de trayecto y calibre normales. Ateromatosis calcificada aortica y coronaria. Múltiples linfonodos mediastínicos y cervicales calcificados, ninguno mayor a 10 mm en su diámetro menor. Pequeñas calcificaciones mamarias derechas y vasculares en región pectoral izquierda. En la porción visible del abdomen se visualiza múltiples linfonodos calcificados y nódulos calcificados en el bazo, probablemente granulomas. Leve dilatación de la vía biliar intra y extrahepática. Espondilosis dorsal, resto del esqueleto torácico sin lesiones.
Impresión: Opacidad de vidrio esmerilado en el segmento apical del lóbulo superior, que podría ser inflamatoria. Enfermedad pulmonar difusa con algunos elementos de fibrosis, con patrón de probable UIP. Arteria pulmonar aumentada de diámetro, podría representar hipertensión pulmonar. Ateromatosis aórtico-coronaria. Pequeño nódulo pulmonar del lóbulo superior derecho, de naturaleza indeterminada. Bronquiectasias bilaterales.